TC de tórax
Hallazgos: Árbol traqueo-bronquial principal permeable. Pulmones sin imágenes de condensación. Nódulos en el segmento ápico posterior del LSI de 4 mm (imagen 49) y de 4 mm en el segmento basal lateral de LII (imagen 191), sin variaciones en comparación con examen previo. Superficies pleurales y pericardio sin alteraciones. Corazón de tamaño normal. Grandes vasos mediastínicos de trayecto normal, ateromatosis aórtica y de vasos supraorticos. Disminución de calibre de las venas yugular interna y braquiocefálica izquierdas. No se observa linfonodos mediastínicos mayores de 10 mm. Ha disminuido de tamaño la adenopatía cervical izquierda descrita previamente, mide 7 mm (imagen 26). Reservorio de quimioterapia en pared torácica derecha, con extremo distal en vena cava superior. Catéter de quimioterapia izquierdo con extremo distal en vena cava superior. Esqueleto torácico sin lesiones traumáticas ni infiltrativas. Foco de enostosis cabeza humeral izquierda. Espondilosis dorsolumbar. Nódulo tiroideo izquierdo sin cambios.
Impresión: Nódulos pulmonares izquierdos, estables. Disminución de tamaño de la adenopatía cervical izquierda. Signos de trombosis venosa crónica yugular y braquiocefálica izquierdas. Nódulo tiroideo izquierdo. Ateromatosis aórtica.